Tomografía computada de tórax
Hallazgos: Se obtuvo adecuado contraste a nivel del tronco y las ramas de la arteria pulmonar, no encontrando imágenes de trombo hasta el nivel segmentario. El tronco de la arteria pulmonar mide 2 cm. La relación de diámetro entre ventrículo derecho y ventrículo izquierdo es menor a 1. No se observa derrame pleural. En el parénquima pulmonar no observo focos de condensación ni masas pulmonares. Aorta torácica elongada y tortuosa. Corazón de tamaño normal.
Impresión diagnóstica: Sin evidencias de tromboembolismo pulmonar.